TOMOGRAFÍA COMPUTADA DE TÓRAX
HALLAZGOS: Vía aérea principal permeable. Se ha retirado el tubo traqueal. Todos los focos de condensación antes descritos en el pulmón derecho han disminuido significativamente de tamaño, el foco principal compromete el lóbulo medio, áun presenta áreas hipodensas y algunas cavitaciones, pero de menor tamaño. Bandas atelectásicas bibasales. Se ha resuelto el derrame pleural. No se identificaron linfonodos mayores de 10 mm. Corazón y vasos del mediastino sin cambios. Sonda enteral avanzada a estómago. Se ha retirado el catéter central derecho. Resto sin cambios significativos.